Descripción de hallazgos:
Examen técnicamente adecuado con suficiente contraste a nivel del tronco de la arteria pulmonar y sus ramas principales. No se observan defectos de llene en el tronco de la arteria pulmonar ni en sus principales ramas. Corazón de tamaño normal. No se observa derrame pericárdico. La relación del VI/VD es menor a 1. Grandes vasos mediastínicos de calibre y trayecto conservados. La arteria pulmonar mide hasta 20 mm. Superficies pleurales sin alteraciones. No se observa derrame pleural. Árbol traqueo-bronquial principal permeable. Pulmones adecuadamente insuflados, sin focos de condensación ni nódulos sospechosos. No se observan linfonodos mediastínicos mayores de 10 mm de diámetro menor. Adenopatías axilares bilaterales, de hasta 20 mm, y cervicales bajas, de predominio izquierdo de hasta 13 mm. Esqueleto torácico sin lesiones traumáticas ni otro pinzamientos.

Impresión:
Examen sin evidencia de tromboembolismo pulmonar. Adenopatías axilares y cervicales bilaterales, inespecíficas.